Informe de TC de tórax

Hallazgos:
Árbol traqueo-bronquial principal permeable. No se observan imágenes de condensación. Pequeña opacidad nodular en vidrio esmerilado de 4 mm en segmento apical posterior derecho, adyacente a la cisura (Imagen 132). Tenues focos de atenuación en vidrio esmerilado en língula y segmento basal posterior, inespecíficos. Superficies pleurales lisas, no se observa derrame pleural. Corazón de tamaño normal. Discreto derrame pericárdico. Grandes vasos mediastínicos de trayecto y calibre normales. No se observan linfonodos mediastínicos aumentados de tamaño. Esqueleto torácico con múltiples lesiones osteolíticas y osteoblásticas, descritas en exámenes previos y visibles como focos hipercaptantes en cintigrama óseo de hace un año; incluyendo T2, T11 y T12 y arcos costales 7, 8 y 10, además de ambos hombros, de aspecto no agresivo y concordante con el antecedente clínico. Tiroides aumentada de tamaño. Reservorio de quimioterapia en región pectoral anterior izquierda, conectado a catéter yugular, con extremo distal en vena cava superior.

Impresión diagnóstica:
Pequeño nódulo subsólido apical derecho, de carácter indeterminado. Múltiples lesiones óseas, osteoblásticas y osteolíticas; en el contexto de osteogénesis imperfecta.